Informe de TC de tórax

Hallazgos:
Árbol tráqueo-bronquial principal permeable. Grandes vasos mediastínicos de trayecto y calibre normal. Pulmones bien insuflados, sin imágenes de condensación ni nódulos. Como variante anatómica, desde el bronquio basal comun izquierdo se origina en forma independiente el bronquio segmentario basal media. Este segmento se observa disminuido de tamaño y con bronquiectasias. Bronquiectasia en el segmento basal posterior izquierdo. No se observa derrame pleural. No se observa linfonodos mediastínicos aumentados de tamaño. Cámaras cardiacas de tamaño normal.

Impresión diagnóstica:
Bronquiectasias en el segmento basal medial del lóbulo inferior izquierdo.